Tomografía computada de tórax
Hallazgos: Árbol traqueo-bronquial principal permeable. Pulmones adecuadamente insuflados, sin imágenes de condensación. Retículo subpleural bilateral, asociado a algunas bronquiolectasias por tracción sin imágenes de panalización. No se identifica derrame pleural. Corazón de tamaño normal. Pericardio sin alteraciones. Ateromatosis de arterias coronarias. Grandes vasos mediastínicos de trayecto y calibre normales. Ateromatosis aórtica. No se observan linfonodos mediastínicos aumentados de tamaño. Esqueleto torácico sin lesiones traumáticas ni infiltrativas evidentes. Cambios degenerativos de la columna dorsal. Luxación anterior y antigua de hombro derecho Esófago torácico de grosor y morfología normal. Hernia hiatal por deslizamiento, asociado a moderado engrosamiento parietal gástrico.
Impresión: Hernia hiatal por deslizamiento y moderado engrosamiento parietal gástrico que se sugiere estudiar dirigidamente. Signos de enfermedad pulmonar difusa inicial con elementos de fibrosis. Ateromatosis aorto-coronaria.